TC de tórax

Descripción de hallazgos:
Examen técnicamente adecuado, con buena opacificación de la arteria pulmonar y sus ramas. No se observa defectos de llene en el árbol arterial pulmonar compatibles con trombos. Grandes vasos mediastínicos de disposición normal. Tronco de la arteria pulmonar de calibre aumentado, mide 30 mm de diámetro. Corazón de tamaño aumentado, a expensas de cavidades izquierdas, con relación VD/VI < 1, pericardio sin alteraciones. No se observan linfonodos mediastínicos aumentados de tamaño. Árbol traqueo-bronquial principal permeable. Pulmones adecuadamente insuflados, sin imágenes de condensación. Se identifican algunas opacidades reticulares en la porción declive del pulmón derecho, inespecíficas. Nódulo pulmonar de 3 mm en el lóbulo medio (imagen 164). Nódulo de 4 mm en el segmento superior del lóbulo inferior izquierdo (imagen 151). Pequeños nódulos pulmonares bilaterales calcificados, menores a 4 mm, de aspecto secuelar. No se observa derrame pleural. Esqueleto torácico sin lesiones traumáticas ni infiltrativas evidentes. Cambios degenerativos de la columna dorsal. Incidentalmente se identifica un nódulo tiroideo derecho, que se sugiere estudiar dirigidamente con ultrasonido.

Impresión:
Examen sin evidencias de tromboembolismo ni signos sugerentes de disección aórtica. Aumento de calibre del tronco de la arteria pulmonar.Cardiomegalia. Nódulos pulmonares bilaterales, de naturaleza indeterminada.